INFORME DE TC DE TÓRAX
HALLAZGOS: Arbol traqueo bronquial principal permeable. Retículo intralobulillar de distribución subpleural y predominante en segmentos medio en el eje cefalo caudal, asociado a la presencia de bronquiectasias y bronquiolectasias por tracción. Ha aumentado discretamente en relación a examen del año 2012. Nódulos completamente calcificados en el segmento apical del LSD. Superficies pleurales sin alteraciones. Aorta elongada de calibre normal con placas ateromatosas, algunas calcificadas a nivel del arco y porcion descendente. Tronco de la arteria pulmonar de calibre en el limite normal maximo. No se observan linfonodos mediastínicos aumentados de tamaño.
IMPRESIÓN DIAGNÓSTICA: Enfermedad pulmonar difusa fibrosante, inconsistente con UIP (por la ausencia de gradiente craneo caudal ), con discreto aumento con respecto a examen previo.